Hallazgos:
Tráquea y bronquios principales permeables, el pulmón izquierdo presenta disminución difusa de la densidad de sus parénquima con escasas imágenes vasculares y hay asimetría de las arterias pulmonares de modo que son de menor calibre a izquierda, se asocia a alteración de la vía aérea con oclusiones a nivel segmentario, bronquios de pared engrosada y algunas bronquiectasias, secuela parenquimatosa parcialmente calcificada en banda en lóbulo superior izquierdo. A derecha se observa campo pulmonar de transparencia normal, sin áreas de condensación. Atelectasia pasiva del lóbulo inferior derecho. Derrame pleural bilateral de leve cuantía. Opacidad pulmonar con calcificaciones en el lóbulo superior derecho. Sonda por esófago torácico con extremo distal dirigido hacia el abdomen. Aorta torácica de calibre normal con calcificación del arco y el segmento ascendente. Arteria pulmonar aumentada de calibre a nivel del tronco y la rama derecha, el tronco mide 28 mm. Corazón de tamaño normal.

Impresión:
Alteración difusa de la vía aérea con patrón de bronquiolitis obliterativa, con mayor compromiso del pulmón izquierdo, donde se observa escaso parénquima pulmonar. Cicatrices parenquimatosas en ambos vértices pulmonares mayor a izquierda. Derrame pleural bilateral de leve cuantía.